Informe de TC de tórax

Antecedentes:
Obs tromboembolismo pulmonar. Disnea.

Descripción de hallazgos:
En la rama pulmonar principal derecha se observa un defecto inferior periférico de 19 mm de diámetro, de contornos bien delimitados y sin calcificaciones. Su estructura es homogénea y evidencia de captación de medio de contraste desde 50 a 138 UH. En el resto del territorio vascular pulmonar no se observan defectos de llene que sugieran trombos. El tronco de la arteria pulmonar aumentada de calibre, mide 37 mm. La rama derecha mide 27 mm y la rama principal izquierda 22 mm. Arterias segmentarias de mayor calibre en las regiones superiores. Aorta torácica de trayecto y calibre conservado. Placas de ateroma en la pared aórtica y arterias coronarias. Vena pulmonar inferior izquierdo menor calibre que lo habitual. Corazón de tamaño normal, sin signos sobrecarga derecha. Leve aumento de calibre de arterias bronquiales. Tráquea y bronquios permeables. No se observan focos de condensación o nódulos sospechosos. Superficies pleurales normales. Fractura por aplastamiento de cuerpos vertebrales dorsales.

Impresión:
Defecto de llene periférico en arteria pulmonar principal derecha con aspecto de corresponder a un trombo crónico. Una lesión parietal proliferativa parece menos probable. Aumento de calibre de la arteria pulmonar. Aterosclerosis aórtica y coronaria.